Tomografía computada de tórax

Hallazgos:
Vía aérea principal permeable. No se observa focos de condensación. Atelectasia de gran parte de los lóbulos inferiores y del lóbulo medio, otras atelectasias en banda en los lóbulos superiores. Derrame pleural bilateral leve, algo mayor a izquierda. Neumotórax laminar izquierdo residual. Leve enfisema pulmonar paraseptal. Grandes vasos mediastínicos permeables. Destaca leve disminución de calibre de la aorta ascendente en relación a sitio de canulación, con irregularidad de la pared anterior. Placas de ateroma calcificadas en aorta descendente y arterias coronarias. Corazón de tamaño normal. Mínima cantidad líquido pericárdico. No se observa trombos intracavitarios. Cambios de revascularización miocárdica. Burbujas de gas en el mediastino anterior, no se observaron colecciones delimitadas, sólo un discreto aumento de densidad del tejido adiposo y líquido laminar, en contexto post quirúrgico. Leve enfisema de partes blandas cervical inferior y pectoral bilateral. Catéter yugular derecho con extremo distal en vena cava superior. Electrodos epicárdicos. Alambres de esternotomía continuos y bien alineados. No se observa signos de osteólisis. Líquido laminar perivesicular, inespecífico.

Impresión diagnóstica:
Atelectasias bilaterales. Leve derrame pleural bilateral. Neumotórax laminar izquierdo residual y cambios postquirúrgicos en mediastino anterior. Los hallazgos descritos en aorta ascendente pueden ser secundarios a pequeño hematoma mural en relación a sitio de canulación. Enfisema pulmonar. Ateromatosis aortocoronaria.